TC DE TÓRAX

HALLAZGOS:
Artefacto de movimiento que limita parcialmente la evaluación. Árbol tráqueo-bronquial principal permeable. Pulmones adecuadamente insuflados, sin imágenes de condensación ni nódulos mayores de 3 mm. Superficies pleurales y pericardio sin alteraciones. Corazón de tamaño normal. Grandes vasos mediastínicos de trayecto y calibre normales. Placas parietales calcificadas aórticas y escasas en arterias coronarias. Linfonodos hiliares y mediastínicos de tamaño normal. Hernia hiatal por deslizamiento. Fractura del cuerpo vertebral de L1.

IMPRESIÓN DIAGNÓSTICA:
Ateromatosis aórtica y coronaria. Fractura del cuerpo vertebral de L1. Hernia hiatal.